Informe de TC de tórax
Hallazgos: Tráquea y bronquios fuentes permeables. Persisten el engrosamiento pleuroaplical bilateral secuelar y las bronquiectasias quísticas agrupadas en el segmento apicoposterior asociado a atelectasia residual. Nódulos sólidos del segmento apical (70 y 74) y nódulo en vidrio esmerilado del segmento basal posterior derecho (277), sin cambios. No se observa condensación ni derrame pleural. Corazón de tamaño normal. Sin derrame pericárdico. Grandes vasos mediastínicos de calibre y trayecto normal. No se observan linfonodos mediastínicos aumentados de tamaño Esqueleto torácico sin lesiones destructivas. Espondilosis de columna vertebral. Foco de esclerosis de la 8va costilla, sin variación.
Impresión diagnóstica: Nódulos sólidos del lóbulo superior derecho y en vidrio esmerilado el lóbulo inferior derecho, indeterminados. Cambios cicatriciales en ambos ápices pulmonares, asociado a bronquiectasias a izquierda.